Informe de TC de tórax

Hallazgos:
Árbol traqueo-bronquial principal permeable. No se observan imágenes de condensación. Cuatro nódulos sólidos pulmonares derechos, el de mayor tamaño ubicado en el segmento basal lateral del lóbulo inferior derecho, que mide 6 mm (imágenes 166, 206, 239, 251, 263). Superficies pleurales y pericardio sin alteraciones. Corazón de tamaño normal. Grandes vasos mediastínicos permeables y de calibre normal. Como variante anatómica se identifica una arteria vertebral izquierda que nace directamente del cayado aórtico. No se observa linfonodos mediastínicos aumentados de tamaño. Esqueleto torácico sin lesiones traumáticas ni infiltrativas. Cambios degenerativos de la columna dorsal.

Impresión:
Nódulos pulmonares sólidos derechos, inespecíficos.